TC DE TÓRAX
DESCRIPCIÓN DE HALLAZGOS: Arbol traqueo bronquial principal permeable. Enfermedad intersticial pulmonar caracterizada por opacidades parchadas en vidrio esmerilado, asociado a signos de fibrosis determinada por opacidades lineales y bronquiectasias por tracción de distribución tanto periferica como peribroncovascular, en este control hay leve progresión caracterizada por mayor componente reticular hacia LSD y lingula. No se identifica derrame pleural. Nódulo de 6 mm en el segmento anterior del lóbulo superior derecho, sin cambios. Tres nódulos en segmento lateral del lóbulo medio de 4, 6 y 5 mm. respectivamente. Nódulos de 2 y 3,5 mm en el segmento apico posterior del lóbulo superior izquierdo. Pequeño nódulo de 2 mm. En segmento lingular del lóbulo inferior izquierdo. Grandes vasos mediastínicos de trayecto y calibre normal, con placas cálcicas parietales, sin cambios. Linfonodos mediastínicos menores a 10 mm. Corazón de tamaño normal. Nódulo tiroideo derecho, hipodenso, de 9 mm. Incidentalmente se observa hernia supraumbilical de contenido adiposo e intestinal, sin signos de complicación actual.
IMPRESIÓN: Enfermedad pulmonar intersticial difusa con signos de discreta progresión de componente fibroso, su patrón es sugerente de neumonía intersticial por hipersensibilidad. Nódulos pulmonares bilaterales, de naturaleza indeterminada. Nódulo tiroideo derecho.